Hallazgos:
Tubo traqueal bien posicionado. Tráquea y bronquios principales permeables. Pulmones poco insuflados, extensas consolidaciones de ambos lóbulos inferiores sin evidencia de cavitación, focos de condensación más pequeños en los lóbulos superiores, de distribución parcheada. Derrame pleural bilateral, que presenta adherencias y áreas de encapsulamiento a ambos lados. Aorta torácica con moderado ateroma calcificado en el arco y segmento descendente, calcificaciones de la válvula aórtica. Corazón de tamaño conservado. No observo derrame pericárdico. Adenopatías mediastínicas no confluentes en ubicación paratraqueal y subcarinal. Incidentalmente, se observa un gran nódulo tiroideo izquierdo. Sonda enteral por esófago torácico con extremo distal dirigido hacia el abdomen.

Impresión:
Extensos focos de consolidación en ambos lóbulos inferiores y focos parcheados en el resto del parénquima pulmonar. Adenopatías mediastínicas que podrían ser reactivas. Ateromatosis aórtica con esclerosis valvular asociada. Nódulo tiroideo izquierdo. Derrame pleural bilateral con signos de organización.